Descripción de hallazgos: El nacimiento de las arterias coronarias es normal. La dominancia es derecha. La medición del calcio coronario es de 0 UA. El tronco de la arteria pulmonar mide 30 mm. Corazón de tamaño conservado, no se observa derrame pericárdico. Linfonodos mediastínicos de tamaño normal. Parénquima pulmonar sin alteraciones. Estómago con signos de by-pass resectivo. Pequeña hernia hiatal por deslizamiento.
Impresión: Score de calcio de 0 UA. Pequeña hernia hiatal.